ANTECEDENTES CLINICOS: Fractura del segundo arco costal anterior derecho, cercano a la unión costo condral, sin significativo aumento de las partes blandas peri lesionales, ni alteración de la estructura ósea que sugiera una fractura patológica. Árbol traqueo bronquial principal permeable, presencia de secreciones en leve cuantía en la tráquea y el bronquio principal derecho. Derrame pleural derecho de moderado a severo, la densidad del contenido es similar a la del agua, no se logra determinar el grosor de las hojas pleurales, dado que no se utilizó contraste. En el parénquima pulmonar se advierte atelectasia pasiva del lóbulo inferior derecho en contexto del derrame recién descrito, mínimo enfisema de distribución para septal y predominio en lóbulos superiores. A izquierda no se observa derrame pleural. La aorta y la arteria pulmonar presentan calibre normal existiendo abundantes calcificaciones en la aorta y las arterias coronarias.

Impresión diagnóstica:
Fractura costal anterior derecha. Derrame pleural derecho. Leve enfisema pulmonar.